TC de tórax

Descripción de hallazgos:
Árbol traqueo-bronquial principal permeable. Bronquiectasias cilíndricas en el lóbulo superior derecho y en ambos lóbulos inferiores. Atelectasias subsegmentarias en el lóbulo medio y língula. Leve enfisema paraseptal en ambos ápices pulmonares. Nódulo sólido espiculado de 10 mm en el segmento apical del lóbulo superior derecho (imagen 51, serie 1). Otro nódulo sólido de similares características de 10 mm ubicado en el segmento anterior del lóbulo superior izquierdo. (Imagen 114, serie 1). Nódulos pulmonares sólidos en el lóbulo inferior izquierdo, el mayor de ellos de 7 mm ubicado en el segmento superior. (Imagen 146, serie 1). Nódulos sólido subpleurales bilaterales de hasta 7 mm. Cardiomegalia. No se observa derrame pericárdico significativo. En el mediastino visceral, se identifica una masa de partes blandas retrocardíaca, con íntimo contacto con el seno coronario y el atrio derecho. Mide 40 x 42 x 26 en sus ejes mayores. Grandes vasos mediastínicos de trayecto y calibre normales. Leve ateromatosis calcificada en el arco aórtico y en las arterias coronarias. Múltiples adenopatías mediastínicas e hiliares, de hasta 20 mm. Acuñamiento anterior del cuerpo vertebral de T9 y leve acuñamiento de la plataforma superior del cuerpo vertebral de T11. Imagen sugerente de hemangioma en el cuerpo vertebral de T10.

Impresión diagnóstica:
Masa de aspecto neoplásico en el mediastino visceral asociado a múltiples adenopatías hiliares y mediastínicas. Nódulos sólido pulmonares bilaterales, destacando nódulos espiculados biapicales de aspecto sospechoso. Leve enfisema pulmonar. Atelectasias subsegmentarias en el lóbulo medio y língula. Cardiomegalia. Acuñamientos de cuerpos vertebrales T9 y T11.